INFORME DE TC DE TÓRAX
HALLAZGOS: Tráquea y bronquios principales permeables y de calibre conservado. Persiste una pequeña opacidad nodular en el segmento lateral del lóbulo inferior derecho, de aspecto benigno, sin cambios. No se observan focos de condensación. Banda lineal de aspecto cicatricial en el lóbulo superior derecho. Grandes vasos de configuración y calibre conservado. Corazón de tamaño normal. No se observan linfonodos hiliares o mediastínicos aumentados de tamaño. Glándulas suprarrenales normales. Catéter de quimioterapia con extremo en vena cava superior.
IMPRESIÓN: Examen sin hallazgos sugerentes de diseminación secundaria intratorácica.